Tomografía computada de tórax
Hallazgos: Tráquea y bronquios principales permeables. No se observan focos de condensación en el parénquima pulmonar. Algunas zonas de fibrosis y bronquiolectasias por tracción en relación a osteofitos de la columna vertebral. Pequeñas áreas de opacificación en vidrio esmerilado en el lóbulo superior izquierdo. Mínimo enfisema centrolobulillar. Nódulos pulmonares bilaterales, los mayores de 7 mm en lóbulo superior izquierdo (imagen 53) y de 6 mm en lóbulo superior derecho, este último de contornos espiculados (imagen 101). Engrosamiento lineal de los septos interlobulillares del parénquima pulmonar circundante al hilio pulmonar izquierdo. Pleuras y pericardio sin alteraciones. Corazón de tamaño normal. Grandes vasos mediastínicos de trayecto habitual. Tronco de la arteria pulmonar mide 30 mm. Aorta de calibre normal con placas de ateroma calcificadas. Linfonodo paratraqueal superior derecho de 11 mm. Linfonodos hiliares bilaterales de hasta 10 mm. No se observan lesiones óseas destructivas. Litiasis parcialmente calcificadas en vesícula biliar.
Impresión: Engrosamiento de los septos interlobulillares perihiliar izquierdo, asociado a opacidades en vidrio esmerilado en el lóbulo superior izquierdo, compatible con un foco inflamatorio-infeccioso. Adenopatías hiliares y mediastínicas. Mínimo enfisema centrolobulillar. Nódulos pulmonares bilaterales de naturaleza indeterminada. Se sugiere controlar. Leve aumento de calibre del tronco de la arteria pulmonar, lo cual puede estar en contexto de hipertensión pulmonar. Ateromatosis aórtica. Colelitiasis.